Hallazgos: Tráquea y bronquios principales permeables y de calibre conservado. En el lóbulo inferior izquierdo se observan dos focos de condensación que comprometen el segmento antero medial y lateral, con broncograma aéreo y de morfología nodular. Alrededor de este foco se observan áreas de aumento de densidad en vidrio esmerilado y engrosamiento de paredes bronquiales. No se observa derrame pleural a este lado. En el lado derecho se observa moderado derrame pleural sin signos de loculación. No es posible evaluar el grosor de la pleural en este examen sin uso de contraste endovenoso. Condensación periférica del segmento lateral y anterior del lóbulo inferior y del segmento medial del lóbulo medio, de ubicación periférica, asociada a bandas parenquimatosas, también de morfología nodular. Imágenes de leve enfisema. Grandes vasos de configuración y calibre normal. Ateromatosis aórtica y de arterias coronarias. Corazón de tamaño normal. Adenopatía adyacente al arco aórtico y arteria pulmonar, esta última de 18 mm de diámetro. Adenopatía paracardíaca de 7 mm de diámetro.
Impresión: Condensación en el lóbulo inferior izquierdo. Condensación periférica en el lóbulo inferior derecho y lóbulo medio. Moderado derrame pleural derecho. Dada la morfología nodular de estas condensaciones se sugiere control estricto y descartar la posibilidad de una enfermedad neoplásica primaria o concomitante. Ateromatosis aórtica y de arterias coronarias. Adenopatías mediastínicas.